TC DE TÓRAX
HALLAZGOS: Adecuado contraste de la arteria pulmonar y sus ramas. Defectos de llenado y dilatación que comprometen la rama interlobar derecha, ramas segmentarias de todos los lóbulos del pulmón derecho, todos los segmentos del LSI y rama subsegmentaria basal anteromedial del LII, compatibles con trombos. La arteria pulmonar mide 28 mm. Corazón con aumento de tamaño del VD, con leve inversión del septo interventricular hacia la izquierda. No se observa derrame pericárdico ni trombos intracavitarios. Leve derrame pleural izquierdo. Aorta torácica permeable y de calibre normal. Placas de ateroma parcialmente calcificadas parietales aórticas. No se identificaron adenopatías. Ascenso de la cúpula frénica derecha. Vía aérea principal permeable. Atelectasia de gran parte del lóbulo medio y atelectasia del segmento basal posterior del lóbulo inferior izquierdo. Bandas atelectásicas en el lóbulo inferior derecho. Sin lesiones óseas de carácter agresivo. Clips en el plano cutáneo del hemiabdomen superior. En el lecho vesicular se observa una colección con densidad líquida de 56 x 43 mm, destaca presencia de algunas imágenes hiperdensas en su espesor. Lesión focal hepática hipodensa en el segmento II de aproximadamente 18 mm, que puede corresponder a quiste.
IMPRESIÓN DIAGNÓSTICA: Tromboembolismo pulmonar de aspecto agudo lobar y segmentario bilateral, con signos de sobrecarga ventricular derecha. Atelectasias bilaterales. Leve derrame pleural izquierdo. Ateromatosis aórtica. Colección líquida del lecho vesicular, con imágenes hiperdensas en su espesor, que pueden corresponder a litiasis remanente, parece menos probable sangrado activo.